Tomografía computada de tórax
Hallazgos: Árbol traqueo-bronquial principal permeable. No se observa imágenes de condensación ni nódulos sospechosos. Atelectasias subsegmentarias en ambos segmentos basales posteriores de los lóbulos inferiores. Superficie pleural y pericardio sin alteraciones. Mínimo plano de clivaje adiposo entre la pared posterior del esternón y el pericardio. Corazón de tamaño normal. Calcificaciones en arterias coronarias. Aorta de calibre normal en todos sus segmentos, con calibre máximo de la porción ascendente de hasta 35 mm. Escasas calcificaciones parietales en el arco aórtico. Placas calcificadas en origen del tronco braquiocefálico izquierdo y en arteria subclavia derecha. Tronco de la arteria pulmonar mide 28 mm de diámetro. Resto de grandes vasos de calibre y trayecto conservados. No se observa linfonodos mediastínicos aumentados de tamaño. Esqueleto torácico sin lesiones traumáticas ni infiltrativas evidentes.
Impresión: Ateromatosis aorto coronaria y de vasos supraaórticos.